TOMOGRAFÍA COMPUTADA DE TÓRAX

HALLAZGOS:
Árbol traqueo-bronquial principal permeable. Sin imágenes de condensación ni nódulos menores 4 mm Bandas atelectasicas segmento basal posterior izquierdo Superficies pleurales y pericardio sin alteraciones. Sin derrame pleural Corazón de tamaño normal. Grandes vasos mediastínicos de trayecto y calibre normales. Aorta ascendente mide 25 mm, aorta descendente 21mm y tronco de la arteria pulmonar 22 mm No se observan linfonodos mediastínicos aumentados de tamaño. Esqueleto torácico sin lesiones.

IMPRESIÓN DIAGNÓSTICA:
Examen sin hallazgos patológicos.